Hallazgos: Tráquea y bronquios principales permeables. Leve engrosamiento de las paredes bronquiales bilaterales. Bronquiectasias cilíndricas y varicosas en bronquios segmentarios y subsegmentarios del lóbulo superior derecho, lóbulo medio, ambos lóbulos inferiores mayor a derecha y el lóbulo superior izquierdo. Banda pleuroparenquimatosa fibro retractil en el segmento anterior del lóbulo superior izquierdo. Múltiples tapones mucosos bilaterales. Moderado enfisema centrolobulillar bilateral, mayor a derecha. Algunos nódulos centrolobulillares, con caracteres de enfermedad de la vía aérea pequeño. Areas de menor atenuación y vascularización compatibles con atrapamiento aéreo. Engrosamiento del casquete pleural apical, asimétrico. Cisuras accesorias bilaterales. No se identifican áreas de condensación ni derrame pleural. Corazón de tamaño normal. Calcificación en arterias coronarias. Aorta de calibre normal, con múltiples placas de ateroma calcificadas en las paredes. Elongación de tronco vasculares supraaórticos. Arteria pulmonar de 33 mm, levemente dilatada. No se identifican adenopatías en el mediastino. No se observan lesiones óseas son destructivas. Espondilosis y acentuación de la cifosis dorsal. Hemangioma en cuerpo vertebral de T12.
Impresión: Bronquiectasias bilaterales, de predominio en lóbulo superior derecho y segmento superior del lóbulo inferior ipsilateral. Múltiples tapones mucosos asociados. Banda fibroretráctil cicatricial en el lóbulo superior izquierdo. Enfisema pulmonar bilateral, mayor en el pulmón derecho. Signos de bronquiolitis constrictiva. Leve dilatación de la arteria pulmonar, que puede corresponder a fenómenos de hipertensión pulmonar Ateromatosis aortocoronaria. Espondilosis y acentuación de la cifosis dorsal.